TC de tórax
Hallazgos: Artefacto de movimiento respiratorio, que degrada la calidad del estudio. Vía aérea principal permeable. Severo derrame pleural izquierdo, con densidad de agua, sin signos categóricos de loculación, que no ha variado significativamente respecto a examen previo. Este derrame determina atelectasia completa del lóbulo inferior izquierdo y parcial de las regiones posteriores de lóbulo superior izquierdo. Leve derrame pleural derecho. No se observa nódulos pulmonares sospechosos. Grandes vasos del mediastino de calibre conservado. Catéter central izquierdo con extremo distal en aurícula derecha. Corazón de tamaño conservado. No se observa derrame pericárdico. Calcificaciones en arterias coronarias. Numerosas linfonodos cervicales inferiores menores de 10 mm. Linfonodo paratraqueal superior izquierdo de 10 mm. Esqueleto torácico sin lesiones infiltrativas. Acuñamiento del cuerpo vertebral T8.
Impresión diagnóstica: Severo derrame pleural izquierdo y leve derrame pleural derecho, sin cambios significativos. Atelectasia lobar inferior izquierda. Ateromatosis coronaria. Acuñamiento de T8.